Hallazgos:
Tráquea y bronquios de calibre normal, permeables. Leve dilatación bronquial cilíndrica difusa. Enfisema paraseptal y en menor medida centrolobulillar leve. Pequeños nódulos pulmonares calcificados y nódulo calcificado subpleural posterior izquierdo de 10 mm, sin variación. Pequeño nódulo pulmonar de 4 mm lingular (imagen 123), sin cambios. No han aparecido otros nódulos ni focos de condensación. No se identifica derrame pleural. Corazón con leve aumento de tamaño de la aurícula izquierda. Arteria pulmonar de calibre conservado. Aorta de calibre y trayecto normales, con pequeñas placas de ateroma calcificada las paredes. Calcificaciones en arterias coronarias. Catéter venoso de quimioterapia con extremo distal en vena cava superior. No se han agregado adenopatías mediastínicas. Persiste linfonodo retrocrural de 4 mm, sin cambios. Glándula tiroides multinodular, con nódulos de hasta 10 mm sin variación. Cambios degenerativos de la columna dorsal. No se han agregado lesiones óseas destructivas.

Impresión:
Examen sin variaciones respecto del control previo del 19 de noviembre del 2014.